Hallazgos: Árbol traqueo-bronquial principal permeable. Pulmones adecuadamente insuflados, sin imágenes de condensación. Bronquiectasias cilíndricas en el lóbulo medio y en menor medida en la língula y segmento basal lateral del LII, con algunas imágenes de impactación mucosa y densidades lineales de aspecto cicatricial. Superficies pleurales y pericardio sin alteraciones. Corazón de tamaño normal. Grandes vasos mediastínicos de trayecto y calibre normales. Adenopatías paratraqueales, paraaórticas y periesofágicas de hasta 12 mm. Pequeña hernia hiatal por deslizamiento. Lesión focal hepática hipervascular, de 14 mm, parcialmente visualizada en el segmento VI. Esqueleto torácico sin alteraciones significativas.
Impresión: Bronquiectasias cilíndricas en el lóbulo medio y en menor medida en la língula y segmento basal lateral del LII, con impactación mucosa y densidades lineales de aspecto cicatricial. Adenopatías mediastínicas. Pequeña hernia hiatal por deslizamiento. Lesión focal hepática hipervascular, parcialmente visualizada en el segmento VI. Se sugiere estudiar con TC de abdomen y pelvis con medio de contraste.